TC de tórax

Descripción de hallazgos:
Árbol traqueal y bronquios principales permeables. No se identifican imágenes de condensación. No se observan nódulos pulmonares sospechosos. Pequeñas opacidades nodulares pericisurales en región apical y en segmento posterior del lóbulo inferior izquierdo de 3 mm (imagen 49 y 231 respectivamente), que impresionan corresponder a linfonodos intrapulmonares. Pequeño nódulo calcificado en lóbulo inferior izquierdo (imagen 223), benigno. Superficies pleurales y pericardio sin alteraciones. Grandes vasos mediastínicos de calibre y trayecto conservados. Corazón de tamaño normal. No se identifican adenopatías mediastínicas ni axilares. Lesión esclerótica en el cuerpo vertebral de T8, de naturaleza indeterminada. Hemangioma en cuerpo vertebral de T6.

Impresión:
Lesión esclerótica en cuerpo vertebral de T8 de naturaleza indeterminada.